Tomografía computada de tórax
Antecedentes clínicos: Sospecha de tromboembolismo pulmonar, tumor cerebral en estudio, sospecha de linfoma.
Hallazgos: Adecuado contraste de la arteria pulmonar y sus ramas, no se identifica defectos de llene sugerentes de trombos. El tronco arteria pulmonar es de calibre normal. Corazón de tamaño normal. No se observa derrame pericárdico. Aorta torácica permeable de calibre normal, con algunas placas de ateroma parietales hipodensas. No se observa derrame pleural. Linfonodos mediastínicos paratraqueales superior derecho e inferior izquierdo levemente aumentados de tamaño hasta 11 mm. Vía aérea principal permeable. No se observa focos de condensación. Vidrio esmerilado difuso pulmonar bilateral de predominio central asociado a leve engrosamiento septal liso. No se reconoce nódulos de carácter sospechoso. Nódulo calcificado en lóbulo superior derecho, benigno. Esqueleto torácico sin lesiones de aspecto agresivo.
Impresión diagnóstica: Sin evidencia tromboembolismo pulmonar. Vidrio esmerilado bilateral, que puede corresponder a edema o ser de origen inflamatorio. Pequeñas adenopatías mediastínicas, inespecíficas. Ateromatosis aórtica.